Descripción de hallazgos:
Tráquea y vía aérea principal de calibre normal, permeables. En relación a ambas cisuras mayores se identifican opacidades parenquimatosas pulmonares, aplanadas, asociada a leve retracción de los elementos bronquiales, levemente dilatados, de aspecto cicatricial. Engrosamiento pleural apical, bilateral, de aspecto secuelar. Pequeños focos de condensación con elementos de fibrosis en el segmento apical y apico posterior. Se observa algunas opacidades en árbol en brote, tenues, en lóbulo medio y segmentos basales anterior y medial derechos, antero medial izquierdos. También en ambos segmentos superiores de ambos lóbulos inferiores. Nódulo pulmonar de 2mm en segmento basal anterior derecho, segmento apical del lobulo superior derecho, segmento apicopsterior izquierdo, de naturaleza indeterminada. Corazón de tamaño normal. Calcificaciones del plano valvular aórtico y coronarios. También del arco aórtico y aorta descendente. Adenopatía con centro hipodenso en ventana aorto pulmonar, de 12 mm. Grandes vasos mediastínicos de trayecto y calibre normal, permeables.

Impresión diagnóstica:
Hallazgos compatibles con secuela de TBC pulmonar, asociado a imágenes de árbol en brote que traducirian compromiso infeccioso activo. Pequeños nódulos pulmonares bilaterales de naturaleza indeterminada.